Informe de TC de tórax
Descripción de hallazgos: Válvula aórtica funcionalmente bicúspide por rafe entre los senos no coronario y derecho. de pared engrosada y con calcificaciones. Presenta una score de calcio de 4766 UA. Anillo: 23 x 28 mm (perímetro: 81 mm; área: 505 mm²). Origen habitual de las arterias coronarias. La distancia de la coronaria izquierda desde el anillo es de 19 mm. Distancia desde CD es de 15 mm. - Distancia unión sino tubular es de 23 mm. - Seno de Valsalva. 40 x 38 x 37 mm. - Unión sino tubular: 37 mm. - Aorta tubular ascendente: 38 x 37 mm. - Aorta ascendente distal: 38 x 37 mm. - Cayado aórtico: 37 x 35 mm. - Istmo aórtico: 30 x 28 mm. - Aorta descendente proximal: 35 x 35 mm. - Aorta descendente supradiafragmática: 35 x 34 mm. Aorta con leve ateromatosis. No se identifican flap de disección ni hematoma murales. Tronco braquiocefálico permeables, de calibre normal. Origen independiente de la arteria carótida común izquierda en el arco aórtico. Arterias subclavia derecha con diámetro mínimo de 10 mm. Arteria subclavia izquierda con diámetro mínimo de 10 mm. Aorta abdominal con diámetro mínimo de 27 mm. Presenta una placa vulnerable en situación infrarrenal anterior, sin estenosis. Mínima dilatación de aorta infrarrenal. Arterias renales únicas para cada riñón con pequeñas placas de ateroma parcialmente calcificado, sin estenosis significativa. Eje iliofemoral: Derecho: - Ilíaca común: Diámetro mínimo 18 mm - Ilíaca externa: Diámetro mínimo 11 mm - Femoral común derecha a nivel de cabeza femoral: Diámetro mínimo 12 mm Izquierdo: - Ilíaca común: Diámetro mínimo 18 mm - Femoral externa: Diámetro mínimo 12 mm - Femoral común izquierda a nivel de cabeza femoral: Diámetro mínimo de 12 mm. Electrodos de marcapasos en cavidades derechas. El VI presentaba hipertrofia concéntrica con engrosamiento fusiforme del septo de hasta 16 mm en diástole. El diámetro ventricular izquierdo de 5,1 cm en diástole de 3,1 cm del sístole, con fracción de eyección estimada conservada. Tracto salida de amplitud normal. Aurícula izquierda de tamaño conservado. Ateromatosis coronaria. En parénquima pulmonar no se identifican focos de condensación. Escasas imágenes de enfisema. No hay evidencias de derrame pleural. Como hallazgo incidental se observa: - Quiste renales bilaterales. - Pequeño quiste hepático. - Aneurisma de arteria esplénica de 28 mm de diámetro, con paredes parcialmente calcificadas. - Divertículos de colon sin signos de complicación - Aumento de tamaño prostático hasta 61 mm el eje transverso.
Impresión: Válvula aórtica bicúspide funcional por un rafe calcificado, tricomisural. Importante esclerosis valvular aórtica. Ateromatosis aorto coronaria. Ejes íleo femorales de amplitud suficiente.